TC DE TÓRAX

HALLAZGOS:
Aorta torácica sin imágenes parietales hiperdensas ni flap de disección, con una marcada enfermedad ateromatosa, parcialmente calcificada, se superficie irregular, que comprometen principalmente el cayado y aorta descendente, así como los troncos supraaórticos. Las medidas de la raíz de la aorta son: · Anillo valvular: 25 mm. · Porción sinusal: 34 mm. · Unión sino-tubular: 30 mm. · Aorta ascendente: 32 mm. El tronco de la arteria pulmonar mide 23 mm de diámetro. Corazón de tamaño normal. Pericardio sin alteraciones. No se identifican linfonodos mediastínicos aumentados de tamaño. Árbol traqueo-bronquial principal permeable. Moderado enfisema centrolobulillar y paraseptal de predominio en lóbulos superiores, con bulas de hasta 32 mm en el LSI. Opacidades reticulares periféricas de predominio en los lóbulos inferiores, asociadas a algunas bronquiolectasias por tracción. No se observa panalización. Algunos nódulos pulmonares bilaterales de hasta 5 mm. No se observa derrame pleural. Esqueleto torácico sin lesiones destructivas.

IMPRESIÓN DIAGNÓSTICA:
Severa enfermedad ateromatosa de aorta torácica y troncos supraaórticos. Moderado enfisema pulmonar, asociado a elementos de fibrosis. Nódulos pulmonares bilaterales de naturaleza indeterminada.